Tomografía computada de tórax

Hallazgos:
Vía aérea principal permeable. Se ha resuelto el foco condensación del lóbulo medio y ha disminuido significativamente de tamaño el compromiso del lóbulo inferior derecho, persistiendo algunos focos peribroncovasculares. Derrame pleural moderado derecho, de contornos convexos en el lóbulo superior, sin variaciones de cuantía o distribución. No se observa neumotórax. Leve disminución de tamaño de las adenopatías mediastínicas. Resto del examen sin cambios significativos.

Impresión diagnóstica:
Moderado derrame pleural derecho loculado, sin cambios. Resolución del foco condensación del lóbulo medio y disminución significativa de foco del lóbulo inferior derecho.